Tomografía computada de tórax
Hallazgos: Tráquea y bronquios principales permeables. Densidad de partes blandas con imágenes aéreas en la pared posterior de la tráquea compatibles con secreciones. Grandes vasos permeables y de calibre conservado. Extenso compromiso difuso del parénquima pulmonar caracterizado por nódulos distribuidos al azar de mayor cantidad y tamaño que en examen previo, de hasta 22 mm en base derecha y 21 mm en base izquierda. Atelectasia en la base pulmonar izquierda. Derrame pleural a derecha asociada a engrosamiento pleural. Cambios post pleurodesis en el pulmón izquierdo con dos lóculos, uno en el ápice del pulmón izquierdo y otro en la base del mismo pulmón, ambos de similar tamaño y densidad que en examen previo. No se observan linfonodos mediastínicos mayores de 10 mm. Corazón de tamaño normal, sin derrame pericárdico. Reservorio de quimioterapia en hemitórax izquierdo con catéter cuyo extremo distal persiste en la vena braquiocefálica izquierda sin signos de complicación. Lesión esclerótica en cuerpo vertebral de T2 de 4 mm y en L1 de 11mm, no visibles en examen previo.
Impresión diagnóstica: Control Ca pulmonar con extenso compromiso difuso, con aumento de las lesiones pulmonares en cantidad y tamaño. Derrame pleural derecho con engrosamiento pleural de aspecto de implante secundario. Pleurodesis izquierda con lóculos secundarios, de similar tamaño y densidad respecto a examen previo. Lesiones escleróticas vertebrales con aspecto de implantes secundarios.